Tomografía computada de tórax
Hallazgos: Examen limitado por artefacto de movimiento de la paciente. No se observan defectos de llene en el árbol arterial pulmonar compatibles con trombos. Tronco de la arteria pulmonar de 28 mm de diámetro. Cámaras cardiacas de tamaño conservado, con relación VD/VI < 1. Grandes vasos mediastínicos sin alteraciones. No se observan linfonodos mediastínicos aumentados de tamaño. Leve derrame pleural a izquierda. Engrosamiento de la vía aérea difuso con algunos tapones mucosos, asociado a la presencia de bronquiectasias cilíndricas en lóbulo superior izquierdo, lingula y lóbulo medio, destacando imágenes en árbol en brote y nodulos centrolobulillares. No observo imágenes de condensación. Moderada dilatación de la vía biliar intra y extrahepática, el colédoco mide hasta 10 mm. Dilatación del conducto pancreático, asociado a la presencia de imágenes quísticas en el parénquima pancreático. Hernia hiatal. Imagen quística renal izquierda.
Impresión: Examen sin evidencias de tromboembolismo pulmonar. Signos de bronquiolitis infecciosa, de predominio en lóbulo medio y língula, lo que permite plantear como etiología una infección por micobacteria no tuberculosa. (MAC). Leve derrame pleural izquierdo. Dilatación de la vía biliar intra y extrahepática y del conducto pancreático principal, asociado a la presencia de imágenes quísticas en el parénquima pancreático, que hacen plantear la posibilidad de una neoplasia quística del páncreas tipo IPMT de rama principal. Se sugiere estudiar en forma dirigida con RM de páncreas.